Informe de TC de tórax

Hallazgos:
Tráquea y bronquios principales permeables. Dilatación bronquial asociada a tapones mucosos, opacidades peribronquiales y bandas parenquimatosas en lóbulo medio y língula, sin cambios. Dilatación bronquial leve e impactaciones mucosas de la vía aérea distal en restantes lóbulos, sin variaciones, algunos con aspecto de broncoceles en el lóbulo superior derecho. Un nódulo sólido del segmento basal posterior del lóbulo inferior derecho ha aumentado de 4 a 5 mm (imagen 253). Restantes nódulos bilaterales de similar tamaño. Han aparecido áreas de vidrio esmerilado y opacidades centrolobulillares en ambos pulmones, de distribución peribroncovascular, con predominio basal y a derecha y algunos focos de condensación, también peribroncovasculares en lóbulos inferiores. Leve enfisema centrolobulillar y paraseptal sustancial, estable. No ha aparecido derrame pleural ni pericárdico. Corazón de tamaño normal. Aneurisma sacular del arco aórtico, parcialmente calcificado, sin cambios. Ateromatosis aórtica. Signos de trombosis crónica de vena yugular derecha, sin cambios. Reservorio de quimioterapia pectoral derecho, con catéter sin cambio de posición. Linfonodos mediastínicos de tamaño normal. Esófago- entero anastomosis amplia, sin colecciones ni masas circundantes. Esqueleto torácico sin lesiones de aspecto agresivo.

Impresión:
Leve aumento de tamaño de un nódulo pulmonar del lóbulo inferior derecho. Aparición de condensaciones y áreas de vidrio esmerilado, según lo descrito, que pueden ser de origen inflamatorio. Resto del estudio sin variaciones significativas.